Informe de TC de tórax
Hallazgos: Tráquea y bronquios principales permeables, con engrosamientos focales difusos calcificados que comprometen principalmente bronquios principales. En la tráquea se observa respeto de la pared membranosa posterior. Cambios post quirúrgicos de lobectomía superior derecha. No se observa nódulos pulmonares sospechosos. No se observa derrame. Superficies pleurales y pericárdicas sin alteraciones. Corazón de tamaño normal. Grandes vasos mediastínicos de calibre normal. Se observan algunos linfonodos mediastínicos, ninguno de ellos mayor de 10 mm.
Impresión: Control Ca pulmonar operado, sin signos de recidiva local. Enfermedad difusa de la vía aérea, sugerente de traqueobroncopatía osteocrondroplástica.